Antecedentes clínicos:
Neoplasia de colon.

Descripción de hallazgos:
Tráquea y bronquios permeables. Bronquiectasias cilíndricas en la língula y el lóbulo medio No se observan focos de condensación ni nódulos. Cambios fibrosos pleuropulmonares apicales bilaterales. Áreas de menor atenuación en el parénquima pulmonar compatible con obstrucción de la vía aérea distal No se observa derrame pleural. Aorta torácica y arteria pulmonar de calibre conservado. Corazón de tamaño normal. No se observan adenopatías hiliares o mediastínicas. Linfonodos cervicales inferiores axilares normales. Pequeño nódulos tiroideos, menores de 10 mm. Estructura ósea sin lesiones

Impresión:
Examen sin hallazgos sugerentes de diseminación en el tórax. Cambios fibrosis pleuropulmonares apicales. Bronquiectasias cilíndricas basales. Signos de obstrucción de la vía aérea distal.